Tomografía computada de tórax

Hallazgos:
Aorta torácica de calibre y trayecto conservados en todos sus segmentos. No se observa flap de disección, hematoma intramural ni cambios inflamatorios perivasculares. Orígenes de los troncos supraaórticos permeables y de calibre normal, algo elongados. Dilatación y defectos de llene centrales en la arteria pulmonar izquierda, con extensión a ramas lobares y segmentarias y en las ramas para los segmentos del lóbulo superior derecho, segmento superior del lóbulo inferior derecho y subsegmentarias basales posteriores del lóbulo inferior derecho compatibles con trombos. Tronco de la arteria pulmonar de 31 mm de diámetro. Corazón de tamaño aumentado por leve dilatación de cavidades derechas. Calcificaciones en arterias coronarias. Linfonodos mediastínicos de tamaño normal. No se aprecia derrame pleural ni pericárdico. Árbol traqueo-bronquial principal permeable. Focos de relleno alveolar y vidrio esmerilado en el lóbulo inferior izquierdo, con predominio en el segmento basal posterior. Los pequeños nódulos descritos en el segmento anterior del lóbulo superior derecho y basal anterior y posterior del inferior derecho no presentan cambios significativos. Esqueleto torácico con compromiso lítico difuso y secuelas de fracturas costales bilaterales, en contexto de enfermedad de base.

Impresión:
Hallazgos compatibles con tromboembolismo pulmonar agudo lobar, segmentario y subsegmentario bilateral, con signos de sobrecarga ventricular derecha. Relleno alveolar del lóbulo inferior izquierdo, que probablemente corresponda a infarto - hemorragia pulmonar. Resto sin cambios significativos.